Informe de TC de tórax

Hallazgos:
Tráquea y bronquios principales permeables. La pequeña opacidad peribronquiolar de 3 mm en el segmento superior del lóbulo inferior izquierdo, se observa de similar tamaño y características que en estudio pasado. Otra opacidad nodular en vidrio esmerilado de 3 mm en el segmento apical del lóbulo superior derecho (Imagen 84), sin cambios. Escasas imágenes de enfisema. No se observan nuevos nódulos pulmonares ni focos de condensación. No se observa derrame pleural. Corazón de tamaño normal.Pericardio sin alteraciones. Grandes vasos mediastínicos permeables y de diámetro conservado. Ateromatosis parcialmente calcificada aórtica y del origen de los vasos supraaórticos. Reservorio de quimioterapia pectoral derecha con extremo distal del catéter en el atrio derecho. No se observan linfonodos mediastínicos mayores a 10 mm. Lesión nodular de densidad grasa en el espesor del músculo deltoides derecho. Sin cambios. Cambios degenerativos en la columna, principalmente dorsal. No se observan lesiones óseas traumáticas ni destructivas.

Impresión:
Examen sin hallazgos de diseminación torácica.